Hallazgos: Árbol traqueo-bronquial principal permeable. Tubo traqueal con extremo distal a 34 mm de la carina. Persisten extensos focos de condensación y atelectasia bilaterales, de mayor cuantía que en estudio previo, compremeten casi la totalidad de los lóbulos inferiores. La lesión cavitada en la región paramediastinica del LSD permanece sin cambios. No se observa cavitaciones en los focos de los lóbulos inferiores. Leve disminución de los focos de relleno alveolar parcheados de los lóbulos superiores. Leve derrame pleural bilateral. Derrame pericárdico de escasa cuantía, similar a estudio previo.Corazón de tamaño normal. Grandes vasos mediastínicos de trayecto y calibre normales. Ateromatosis aortica y coronaria. Adenopatías subcarinales que miden hasta 11 mm en su diámetro menor. Leve aumento de densidad del tejido adiposo del mediastino superior sugerente de edema. Esqueleto torácico sin lesiones traumáticas ni infiltrativas evidentes. Espondilosis dorsal. Catéter yugular derecho con extremo distal en aurícula derecha. Sonda enteral avanzada en estómago, el que se encuentra sobredistendido, con gas y contenido heterogéneo. Líquido libre peritoneal laminar perihepático.
Impresión: Extensos focos de condensación bilaterales, los de los lóbulos inferiores de mayor tamaño que en estudio previo. Leve disminución de los focos de relleno alveolar de los lóbulos superiores. Lesión cavitada del lóbulo derecho sin cambios significativos. Leve derrame pleural y pericárdico. Resto del examen sin cambios significativos.